HALLAZGOS: Árbol traqueo-bronquial principal permeable. Ha aparecido un foco de condensación nodular en el segmento anterior del lóbulo superior derecho, marginado por tenue vidrio esmerilado. Respecto a estudio previo persiste el foco de condensación periférico del lóbulo medio y algunas de las tenues opacidades en vidrio esmerilado en lóbulo medio y língula. Atelectasias subsegmentarias en lóbulos inferiores se mantienen sin mayores variaciones. No se observa derrame pleural ni pericárdico significativos. Corazón y grandes vasos mediastínicos sin cambios. Tronco de arteria pulmonar de calibre normal, sin defectos de llene en sus ramas principales y segmentarias valorables en este estudio no dirigido. Catéter venoso izquierdo con extremo distal en aurícula derecha. No se han agregado adenopatías hiliares ni mediastínicas. Se ha retirado la sonda enteral.
IMPRESIÓN DIAGNÓSTICA: Ha aparecido un foco de condensación nodular en el lóbulo superior derecho. Dado antecedente considerar etiología infecciosa inflamatoria. El resto del estudio no muestra nuevos hallazgos.